Hallazgos: Vía aérea central permeable. Múltiples opacidades en vidrio esmerilado, bilaterales, parcheadas, asociadas a pequeños focos de condensación en el segmento lingular y ápico posterior del lóbulo superior izquierdo. Se identifica además engrosamiento septal liso de predominio en las bases, asociado a dilatación vascular pulmonar de predominio peribroncovascular. Superficies pleurales y pericardio sin alteraciones. Corazón de tamaño normal. Dilatación del tronco arteria pulmonar, mide 35 mm. Aorta de calibre y trayecto normal, con una placa calcificada en el arco aórtico. Linfonodos prevasculares y paratraqueales inferiores derechos discretamente aumentados de tamaño, similares a estudio previo. Esqueleto torácico sin lesiones destructivas.
Impresión diagnóstica: Opacidades en vidrio esmerilado y focos de condensación bilaterales, parcheados, pueden estar en contexto inflamatorio - Infeccioso. Enfermedad pulmonar difusa, sin elementos de fibrosis, sin cambios significativos respecto a tomografía previa. Dilatación de la arteria pulmonar. Ateromatosis aórtica.